INFORME DE TC DE TÓRAX
ANTECEDENTES: Ca de colon en QMT. Se compara con tomografía previa del 23 de marzo de 2017.
DESCRIPCIÓN DE HALLAZGOS: Árbol traqueo bronquial principal permeable. Ha aumentado de tamaño y extensión la imagen de partes blandas que rodea a los bronquios segmentarios apical y basal posterior del LID. No se observa focos de condensación. Han aumentado de tamaño los nódulos pulmonares bilaterales descritos en estudio previo, a modo de ejemplo el nódulo de mayor tamaño ubicado en el LID actualmente mide 21 mm (previo 17 mm) (imagen 154). Han aparecido nuevos nódulos pulmonares, por ejemplo en la língula se observa un nódulo de 5 mm (imagen 182). No se observa derrame pleural. Corazón de tamaño normal. Grandes vasos mediastínicos de calibre y trayecto conservados. Ateromatosis aórtica y de arterias coronarias. Vía venosa en vena cava superior. No se observan linfonodos mediastínicos aumentados de tamaño. Estructura ósea sin lesiones destructivas o infiltrativas.
IMPRESIÓN: Aumento del tamaño y número de los nódulos pulmonares al comparar con estudio previo.